TC de tórax
Descripción de hallazgos: Tráquea y grandes bronquios permeables, de calibre conservado. Parénquima pulmonar de volumen y arquitectura conservados, no se demostró masas, ni nódulos sospechosos. No observo signos de enfermedad pulmonar intersticial. En mediastino no se demostró adenopatías, timo de tamaño normal para la edad. Corazón y estructuras para mediastino de calibre conservado. No observo derrame pleural, pericardio sin alteraciones. No se demostró lesiones óseas destructivas.
Impresión diagnóstica: Sin hallazgos de significado patológico.